TC DE TÓRAX

HALLAZGOS:
Árbol traqueo-bronquial principal permeable. No se observa imágenes de condensación. Pequeño nódulo calcificado de 2 mm, benigno en el segmento basal posterior del lóbulo inferior derecho (imagen 191). No se observa nódulos sospechosos. Superficies pleurales y pericardio sin alteraciones. Corazón de tamaño normal. Grandes vasos mediastínicos de trayecto y calibre normales. Calcificaciones parietales aórticas. No se observa linfonodos mediastínicos aumentados de tamaño. Esqueleto torácico sin lesiones traumáticas ni infiltrativas evidentes. Tiroides aumentada de tamaño, con nódulos bilaterales, a derecha uno de ellos protruye hacia posterior.

IMPRESIÓN DIAGNÓSTICA:
Bocio nodular. Ateromatosis aórtica.